Hallazgos:
Examen limitado por artefacto de movimiento respiratorio y adquisición en espiración. Vía aérea principal permeable. Moderado ascenso del hemidiafragma derecho, con desplazamiento de las estructuras de la línea media hacia la izquierda. Atelectasia completa del lóbulo inferior derecho. Fenómenos atelectásicos subsegmentarias en el lóbulo inferior izquierdo. No se observa nódulos pulmonares sospechosos. Derrame pleural leve izquierdo. Tronco arterial pulmonar aumentado de calibre hasta 32 mm. Restantes vasos mediastínicos de calibre normal, con extensas calcificaciones parietales aórticas y en troncos supraaórticos. Corazón de tamaño conservado. Linfonodos mediastínicos de tamaño normal. Sonda enteral avanzada a abdomen. Marcapasos en región pectoral izquierda con electrodos con extremos en aurícula y ventrículo derechos. Tiroides aumentada de tamaño, a expensas de un nódulo en el lóbulo izquierdo. Esqueleto torácico sin lesiones destructivas.

Impresión:
Atelectasia lobar inferior derecha que pudiera ser secundaria a parálisis diafragmática. Derrame pleural leve izquierdo. Aumento de calibre del tronco arteria pulmonar. Nódulo tiroideo izquierdo. Ateromatosis aórtica y de troncos supraaórticos.